DESCRIPCIÓN DE HALLAZGOS: Examen técnicamente adecuado, con buena opacificación de la arteria pulmonar y sus ramas. Tronco de la arteria pulmonar de 18 mm de diámetro. Relación VD/VI < 1. Ambos valores en rango normal. Las ramas intrapulmonares de arteria pulmonar presentan calibre normal, en especial no se observa material adosado a sus paredes, ramas ocluidas ni estenóticas. Actualmente, no se observan defectos de llene endovasculares en el árbol arterial pulmonar compatibles con trombos. Restantes vasos mediastínicos sin alteraciones. Corazón de tamaño normal. No se observa derrame pericárdico. No se observan linfonodos mediastínicos aumentados de tamaño. Árbol traqueo-bronquial principal permeable. Resolución de los focos de condensación y vidrio esmerilado, persistiendo a nivel del segmento medial basal una lesión nodular periférica 8 mm, asociado a la presencia de atelectasias subsegmentarias bibasales de aspecto secuelar. No se observa derrame pleural. Esqueleto torácico sin lesiones óseas destructivas.
IMPRESIÓN DIAGNÓSTICA: Examen sin evidencias de tromboembolismo pulmonar agudo ni crónico. Pequeñas opacidades pulmonares residuales en ambos lóbulos inferiores.